Tomografía computada de tórax

Descripción de hallazgos:
Tráquea y bronquios permeables, de calibre normal. Parénquima pulmonar sin focos de condensación ni nódulos sospechosos. Superficies pleurales normales. Grandes vasos del mediastino de trayecto y calibre normal. Corazón de tamaño normal. No se observan linfonodos hiliares o mediastínicos aumentados de tamaño. Nódulos tiroideos bilaterales de hasta 15 mm. Vía venosa con extremo en vena cava inferior. No se observan lesiones óseas.

Impresión:
Examen sin hallazgos sugerentes de diseminación de su enfermedad en el tórax. Nódulos tiroideos.